TC DE TÓRAX
HALLAZGOS: Examen técnicamente adecuado, con buena opacificación de la arteria pulmonar y sus ramas, pero con artefacto de movimiento que disminuye la calidad de la imagen. No se observan defectos de llene en el árbol arterial pulmonar compatibles con trombos. Tronco de la arteria pulmonar aumentada de diámetro, mide hasta 33 mm de diámetro. Cámaras cardiacas de tamaño conservado, con relación VD/VI < 1. Grandes vasos mediastínicos sin alteraciones. Árbol traqueo-bronquial principal permeable. Focos de relleno alveolar y vidrio esmerilado bilaterales, simétricos y difusos, de predominio en lóbulos superiores, algunos periobroncovascular, asociado a engrosamiento del intersticio axial y periférico. Nódulo de 12 mm en segmento superior del lóbulo inferior derecho. Conglomerado de adenopatías supraclaviculares izquierdas que miden aproximadamente 35 x 55 mm , realzan heterogéneamente con el medio de contraste y se extienden hacia el mediastino hasta la región paraaórtica. Superficies pleurales y pericardio sin alteraciones. Esqueleto torácico sin lesiones. Nódulo de 5 mm y 13 mm en lóbulo tiroideo derecho. Incidentalmente se observan cálculos en la vesícula biliar.
IMPRESIÓN: Examen sin evidencias de tromboembolismo pulmonar. Conglomerado de adenopatías supraclaviculares izquierdas con extensión a mediastino. Patrón de Crazy paving en ambos lóbulos superiores que pueden corresponder a linfangitis carcinomatosa. Nódulo pulmonar derecho, con aspecto de implante secundario. Nódulos tiroideos derechos. Colelitiasis.